Hallazgos: Árbol traqueo-bronquial principal permeable. No se observan imágenes de condensación ni nódulos sospechosos. Opacidad nodular triangular adosada a la cisura izquierda mide 3 mm, con el aspecto de un linfonodo intrapulmonar. Superficies pleurales y pericardio sin alteraciones. Corazón de tamaño normal. Grandes vasos mediastínicos de trayecto y calibre conservados. Pequeños linfonodos de la cadena mamaria izquierda y linfonodo prevascular descrito previamente, sin cambios respecto estudio previo. Esqueleto torácico sin lesiones traumáticas ni destructivas.
Impresión diagnóstica: Examen sin evidencia de diseminación torácica.